HALLAZGOS: Árbol traqueo-bronquial principal permeable. Pulmones sin imágenes de condensación ni nódulos sospechosos. Opacidades apicales de aspecto residual. Opacidades lineales irregulares en banda en el segmento superior del lóbulo inferior izquierdo de aspecto residual. Opacidades lineales irregulares periféricas asociadas a retículo intralobulillar basales bilaterales. Superficies pleurales y pericardio sin alteraciones. Corazón de tamaño normal. Grandes vasos mediastínicos de trayecto y calibre normales. Placa ateromatosa en el origen de la arteria subclavia izquierda. Ateromatosis de arterias coronarias. No se observan linfonodos mediastínicos aumentados de tamaño. Esqueleto torácico sin lesiones traumáticas ni infiltrativas evidentes.
IMPRESIÓN: Examen sin hallazgos sugerentes de enfermedad neoplásica en el tórax. Aterosclerosis aórtica y coronaria.